TC DE TÓRAX
DESCRIPCIÓN DE HALLAZGOS: Árbol traqueo-bronquial principal permeable. Extenso enfisema centrolobulillar en ápices pulmonares y panlobar de predominio basal izquierdo. Opacidades reticulo nodurales y con algunas tenues áreas en vidrio esmerilado en segmento lateral del lóbulo superior derecho Condensación periférica de los segmentos basales derechos asociados a leve broncograma aereo. Atelectasia retractil lingular izquierda y bandas atelectásicas bi basales Corazón de tamaño normal. Grandes vasos mediastínicos de trayecto y calibre normales, con extensas calcificaciones parietales en arco No se observan linfonodos mediastínicos aumentados de tamaño.
IMPRESIÓN: Condensación periférica de los segmentos basales derechos, subsegmentaria del lobulo superio posterior y segmento anterior del lobulo superior izquierdo, considerar origen infeccioso, aunque se sugiere controlar de acuerdo a evolucion clinica. Signos de enfisema centrolobulillar y panlobar de predominio izquierdo Atelectasia retractil lingular izquierda bandas atelectásicas bi basales